Hallazgos:
Tráquea y bronquios principales permeables. Respecto a examen previo ya no son visibles los pequeños nódulos pulmonares del lóbulo superior derecho descritos. Cambios post quirúrgicos en ambos lóbulos superiores. No observo foco de condensación. No observo derrame pleural. En el mediastino no hay adenopatías. Estructuras vasculares mediastínicas de calibre normal. Corazón de tamaño normal. No hay derrame pericárdico. Hay un reservorio de quimioterapia en la pared torácica superior izquierda. Catéter con extremo distal a nivel de la cava superior.

Impresión:
Sin evidencias de extensión intratorácica de su enfermedad de base.